TC de tórax

Descripción de hallazgos:
Tráquea y bronquios principales de bifurcación de calibre normal, permeables. Nódulos de 3 mm en segmento posterior del lóbulo superior derecho (imag 75), sin cambios. Nódulo de 6 mm en el segmento basal lateral del lóbulo inferior izquierdo (imag 223), que ha aumentado de tamaño. No se han agregado lesión nodulares pulmonares. Grandes vasos mediastínicos de trayecto y calibre normales, con placas de ateroma calcificadas en las paredes. Corazón de tamaño normal. No se identifican adenopatías mediastínicas ni axilares. Varices periesofágicas de menor cuantía respecto al control previo.

Impresión:
Control hígado trasplantado. Nódulo del LII con discreto crecimiento.. Resto del examen sin variación respecto del control previo del 21 de diciembre del 2017.